TC DE TÓRAX
DESCRIPCIÓN DE HALLAZGOS: Árbol traqueo bronquial principal permeable. No se observa imágenes de condensación. Algunos nódulos pulmonares bilaterales menores de 4 mm. Imagen quística de 9 mm lingular inferior central. No se observa derrame pleural. Grandes vasos mediastínicos de calibre y trayecto normales. No se observan linfonodos mediastínicos aumentados de tamaño. Corazón de tamaño normal. Nódulo hipodenso en lóbulo tiroideo izquierdo de 14 mm.
IMPRESIÓN: Pequeños nódulos pulmonares bilaterales de naturaleza indeterminada. Nódulo tiroideo izquierdo.